Tomografía computada de tórax
Antecedentes clínicos: Observación neumonía por covid 19.
Hallazgos: Vía aérea central principal permeable, con escasa secreción traqueal. Leve engrosamiento bronquial difuso. Focos de opacidad en vidrio esmerilado en zonas posteriores de ambos lóbulos inferiores y otro perihiliar en LID. Existen además algunos pequeños focos pericisurales en el lóbulo medio y en lóbulos superiores. No identifico nódulos pulmonares sospechosos. Nódulo calcificado en LII de 5 mm, benigno. No se aprecia derrame pleural ni pericárdico. Grandes vasos mediastínicos de calibre y trayecto conservado. Calcificaciones en el arco, aorta descendente y en segmentos visibles de la aorta abdominal. Troncos vasculares supraaórticos elongados, con algunas calcificaciones. Corazón de tamaño normal. Extensas calcificaciones y stents en vasos coronarios. Linfonodos mediastínicos menores de 10 mm. Esqueleto torácico sin lesiones agresivas evidentes. Cambios degenerativos y acentuada cifosis en columna dorsal Cálculos parcialmente calcificados intravesiculares. Aneurisma calcificado en hilio esplénico.
Impresión: Hallazgos pulmonares sugerentes de neumonía covid 19. Enfermedad ateromatosa y stents de vasos coronarios. Ateromatosis aórtica y de troncos supraaórticos. Colecistolitiasis.